Informe de TC de tórax
Hallazgos: Vía aérea principal permeable. No se observa condensaciones pulmonares ni nódulos pulmonares sospechosos Grandes vasos mediastínicos de calibre normal. Gran masa hepática descrita en TC abdomen. Cámaras cardíacas derechas desplazadas por la masa descrita. No se observa derrame pleural ni pericárdico. Masa sólida de similar morfología que la masa hepática en el tejido adiposo paracardíaco derecho, mide 55 mm, con nódulos satélite. Masa sólida de 33 mm entre decimoprimera y decimosegunda costillas derechas en pared toracoabdominal posterolateral, con extensión al plano muscular. No se observa linfonodos mediastínicos mayores a 10 mm. Esqueleto torácico sin lesiones infiltrativas ni destructivas. Glándula tiroides aumentada de tamaño.
Impresión: Masas sólidas paracardíacas derechas y en pared torácica derecha de aspecto neoplásico secundario. Bocio.